TC de tórax
Hallazgos: Vía aérea principal permeable. No se identifican focos de condensación. Algunos nódulos pulmonares sólidos que miden hasta 4 mm, sin cambios significativos. Imagen quística de 38 mm en segmento basal medial del lóbulo inferior derecho, sin cambios. No se observa derrame pleural ni neumotórax. Grandes vasos mediastínicos de trayecto y calibre conservado. En este estudio no angiografico se observa resolución de las imágenes de tromboembolismo presentes en estudio previo, sin nuevas imágenes. Corazón de tamaño normal. Calcificaciones coronarias y en la pares aórtica. Linfonodos mediastínicos de tamaño normal. Hernia hiatal por deslizamiento. Nódulo tiroideo en lóbulo izquierdo, que mide 7 mm. No se identifican lesiones óseas significativas.
Impresión: Nódulos pulmonares pequeños, bilaterales, sin cambios respecto a examen previo. Resolucion de tromboembolismo pulmonar. Ateromatosis aórtica y coronaria. Nódulo tiroideo del lóbulo izquierdo, que sugiero estudiar en forma dirigida con ecografía cervical.